TOMOGRAFÍA COMPUTADA DE TÓRAX
DESCRIPCIÓN DE HALLAZGOS: Han aparecido opacidades en vidrio esmerilado en ambos campos pulmonares de distribución parchada, en el segmento anterior del lóbulo superior derecho y en otras zonas de distribución centrolobulillar. Persisten las densidades reticulares intralobulillares en los lóbulos inferiores. No han aparecido nódulos pulmonares. Las adenopatías subcarinales no presentan cambios significativos, miden aproximadamente 10 cm en el eje mayor. Los linfonodos paratraqueales y aorto-pulmonares tampoco presentan cambios significativos. No han aparecido nódulos pulmonares. Cámaras cardíacas de tamaño normal. Las estructuras vasculares mediastínicas no presentan alteraciones. Catéter de quimioterapia en vena cava superior.
IMPRESIÓN: Las lesiones mediastínicas se observan estables en tamaño. Las opacidades pulmonares bilaterales visibles pueden corresponder a manifestación de toxicidad de drogas. No es posible descartar un cuadro infeccioso intercurrente. /addendum 7/5/2010 Addendum escrito por: Addendum: Dice : “Las adenopatias subcarinales no presentan cambios significativos, miden aproximadamente 10 cm en el eje mayor” Debe decir:: “Las adenopatias subcarinales no presentan cambios significativos, miden aproximadamente 3,3 x 2 cm”.